Informe de TC de tórax

Descripción de hallazgos:
Examen limitado por artefacto de movimiento respiratorio. Árbol traqueo-bronquial principal permeable. Han aparecido algunas opacidades en vidrio esmerilado parcheadas bilaterales que son concordantes con el antecedente de covid19. Ha aumentado levemente el derrame pleural izquierdo y se asocia a atelectasia completa del lóbulo inferior. El derrame pleural derecho en el leve mayor cuantía. Corazón aumentado de tamaño, a expensas principalmente de aurículas. Calcificación en arterias coronarias. Leve derrame pericárdico. Grandes vasos mediastínicos de trayecto y calibre normales. Calcificaciones parietales aorticas y en troncos supraaorticos. Catéter venoso en la aurícula derecha. No se observan linfonodos mediastínicos aumentados de tamaño. Esófago de grosor conservado. Esqueleto torácico sin lesiones. Secuelas de fracturas costales anteriores derechas.

Impresión diagnóstica:
Aparición de opacidades en vidrio esmerilado concordantes con el antecedente de covid19. Atelectasia en lóbulo inferior izquierdo. Leve aumento del derrame pleural bilateral. Dilatación biauricular.